Tomografía computada de tórax
Hallazgos: Vía aérea principal permeable. No se observan focos de condensación. Algunos nódulos pulmonares bilaterales menores de 4 mm. No se observa derrame pleural ni neumotórax. Grandes vasos mediastínicos de calibre conservado. Corazón de tamaño normal. Linfonodos mediastínicos de tamaño normal.
Impresión: Examen sin hallazgos de lesión traumática en tórax. Nódulos pulmonares indeterminados.